DESCRIPCIÓN DE HALLAZGOS: Calidad del estudio adecuada, con buena atenuación de tronco pulmonar, sus ramas principales y segmentarias. Defecto de llenado central parcialmente oclusivo en la rama segmentaria para el segmento lateral del lóbulo medio. Tronco pulmonar mide 31 mm. Dilatación de la aorta ascendente hasta 40 mm. Placas de ateroma cálcicas en la pared de la aorta y troncos supraaórticos. Cámaras cardíacas aumentadas de tamaño en forma global, predominando las cavidades derechas, con rectificación del septum inter ventricular. Calcificaciones coronarias. Moderado derrame pericárdico. Reflujo contraste de las venas hepáticas. Adenopatías prevasculares y paratraqueales de hasta 12 mm. Adenopatías axilares de 20 mm y retropectorales de hasta 11 mm a izquierda. Moderado derrame pleural derecho leve izquierdo. Tráquea y bronquios principales permeables. Escasas secreciones traqueales. Opacidades en vidrio esmerilado difusas, de predominio peribroncovascular, que se asocian a focos de condensación parcheados, también de predominio peribroncovascular, que comprometen predominantemente al lóbulo medio y lóbulos inferiores, donde tiende a confluir. Enfisema paraseptal y centroacinar leve. Aumento de volumen asociado y cambios edematosos difusos de la mama izquierda, asociados a engrosamiento del plano dermo-epidérmico. Hernia de Bochdalek derecha, sin signos de complicación. No se observan lesiones óseas de aspecto agresivo.
IMPRESIÓN: Tromboembolismo pulmonar segmentario del lóbulo medido, de aspecto agudo y con signos de sobrecarga derecha. Signos de edema pulmonar agudo asociados a moderado derrame pleural derecho y leve izquierdo. Hallazgos parenquimatosos pulmonares indeterminados para neumonía por COVID-19. Moderado derrame pericárdico. Enfisema pulmonar leve. Dilatación de la aorta ascendente. Adenopatías mediastínicas. Cambios inflamatorios de la mama izquierda asociado a adenopatías axilares y retropectorales ipsilaterales que se sugiere estudiar dirigidamente.